Tomografía computada de tórax
Hallazgos: Artefacto de movimiento y regular opacificación del territorio vascular pulmonar que limitan la interpretación para búsqueda de tromboembolismo. En estas condiciones no se observan defectos de llene que sugieran trombos. El tronco de la arteria pulmonar mide 31 mm. Corazón de tamaño normal. La relación ventrículo derecho - ventrículo izquierdo es menor de 1. Aorta torácica de trayecto y calibre normal. No se observan adenopatías hiliares o mediastínicas. Várices alrededor del esófago torácico en la región distal. Tráquea y bronquios permeables. Pulmones hipoinsuflados y con artefactos de movimiento. No se observa focos de condensación. No se observa derrame pleural.
Impresión: Examen sin hallazgos sugerentes de tromboembolismo pulmonar. Leve aumento de calibre del tronco de la arteria pulmonar. Arterio-esclerosis aórtica.